Hallazgos:
Árbol traqueo-bronquial principal permeable. Se observan múltiples micronódulos de distribución subpleural y perilinfático, de predominio en el segmento anterior del lóbulo superior derecho y el segmento superior del lóbulo inferior derecho. Nódulos no calcificados menores de 4 mm (imágenes 38, 95 y 138) y algunos nodulos calcificados. Imágenes retractiles de aspecto cicatricial con engrosamiento pleural en lóbulos superiores. Moderado enfisema centrolobulillar. Escasas áreas parchadas de fibrosis cortical hacia lóbulos superiores. Pericardio engrosado a 3 mm y con algunas calcificaciones. Corazón de tamaño normal. Calcificación severa de la válvula aortica. Aorta ascendente de aproximadamente 38 mm. El tronco de la arteria pulmonar mide 27,5 mm. Aorta y coronarias con paredes calcificadas. Cambios de cirugía de Revascularización. Aneurisma de la arteria circunfleja proximal , de 13 mm aprox. Linfonodos hiliares derechos calcificados, no se observan linfonodos mediastínicos aumentados de tamaño. Múltiples adenopatías cervicales bilaterales mayores a derecha, algunas de ellas conformando un conglomerado con realce heterogeneo, que desplaza parcialmente la arteria carótida derecha sin comprimirla. Las imágenes de abdomen superior muestran adenopatias paraorticas izquierdas, leve dilatación fusiforne de la aorta abdominal y quistes renales bilaterales de aspecto simple. Esqueleto torácico sin lesiones óseas destructivas.

Impresión diagnóstica:
Adenopatías cervicales derechas y paraorticas en abdomen superior de aspecto neoplasico, sugiere cuadro linfoproliferativo. Micronódulos y nódulos de aspecto indeterminado que podrían corresponder a granulomas, asociado a escasa fibrosis cortical hacia LS ¿sarcoidosis o TBC antigua?. Moderado enfisema centrolobulillar. Posible estenosis aortica. Aneurisma de arteria circunfleja. Engrosamiento y calcificación pericardica, se sugiere descartar fisiología constrictiva. Quistes renales bilaterales de aspecto simple. Ateromatosis aórtica y coronaria, dilatación fusiforme de aorta abdominal.